TC de tórax

Hallazgos:
Árbol traqueo bronquial principal permeable. Se han resuelto los focos de condensación en el LII, persistiendo tenue opacidad en vidrio esmerilado en dicha localización. No se observa nódulos pulmonares sospechosos. Opacidades reticulares intralobulillares asociado a bronquioectasias y bronquiolectasias por tracción de predominio bibasal. Panalización bilateral, de distribución periférica, con un gradiente apico basal, mayor hacia las bases y a derecha de similar cuantía que en el examen previo. Enfisema centrolobulillar y paraseptal, de similar cuantía y distribución que en examen previo. Superficies pleurales y pericardio sin alteraciones. Corazón de tamaño normal. Grandes vasos mediastínicos de trayecto conservado. Dilatación de aorta ascendente, mide 44 mm de diámetro, sin cambios. El tronco de la arteria pulmonar mide 25mm. Ateromatosis cálcica de la aorta, vasos supra aórticos y arterias coronarias. Adenopatía paratraqueal inferior derecha de 14mm, sin variaciones. Esqueleto óseo torácico sin lesiones de aspecto traumático o infiltrativo.

Impresión:
Resolución de focos de condensación en LII. Enfermedad pulmonar fibrosante de patrón UIP asociado a enfisema, sin mayores cambios. Adenopatía mediastínica, sin cambios. Ateromatosis de vasos supra aórticos, aortocoronaria.